DESCRIPCIÓN DE HALLAZGOS: Árbol tráqueo-bronquial principal permeable. Grandes vasos mediastínicos de trayecto y calibre normal. Pulmones bien insuflados, sin imágenes de condensación ni nódulos. No se observa derrame pleural. No se observa linfonodos mediastínicos aumentados de tamaño. Corazón de tamaño normal. Hígado de forma y tamaño. No se observan lesiones focales. Venas hepáticas y vena porta permeables, de calibre normal. Vía biliar intra y extrahepática de calibre normal. Vesícula biliar no visualizada. Clips metálicos en hilio hepático. Páncreas, bazo, glándulas suprarrenales sin alteraciones. Riñones de forma, tamaño y grosor parenquimatoso normales. El riñon izquierdo presenta varios focos de menor concentración del contraste asociado a discreto edema de la grasa perirrenal, sin colecciones. No se identifica nefrolitiasis. Uréteres de trayecto y calibre normal, sin cálculos. Vejiga poco distendida con balón de sonda Foley en su interior. Próstata de tamaño normal. Ascenso del fondo y parte del cuerpo gástrico que determina gran hernia hiatal. Asas de intestino delgado y marco cólico de disposición y calibre normal. Divertículos sin signos de complicación. Aorta torácica, ramas supraaórticas, aorta abdominal y principales ramas intraabdominales con ateromatosis mixta que no determinan estenosis significativa. No se observa líquido libre intraabdominal ni linfonodos retroperitoneales mayores a 10 mm. Esqueleto visible con algunos cambios degenerativos discales multisegmentarios.
IMPRESIÓN: Hallazgos compatibles con pielonefritis aguda izquierda. Divertículos de colon izquierdo no complicados. Extensa ateromatosis mixta de la aórta y de principales ramas.